Tomografía computada de tórax
Hallazgos: Árbol traqueo-bronquial principal permeable. Bronquiectasias arrosariadas en el lóbulo medio e inferior derecho con disminución de la densidad y de la vascularización en estas mismas zonas. Signos de enfermedad intersticial caracterizado por retículo de predominio periférico con leve dilatación bronquial asociada (bronquiectasias por tracción), mayor en el pulmón izquierdo. No se observan signos de panalización. El patrón no tiene un predominio definido, sin embargo presenta distribución heterogénea en los distintos niveles del parénquima. Nódulo pulmonar redondeado de 6 mm en el segmento anterior del lóbulo inferior derecho (imagen 149) Superficies pleurales y pericardio sin alteraciones. Corazón de tamaño normal. Arteria pulmonar de calibre aumentado, mide 33 mm de diámetro mayor, se sugiere estudio contrastado para mejor caracterización. Arteria subclavia y carótida izquierda elongadas. Ateromatosis aortica leve. No se observan linfonodos mediastínicos aumentados de tamaño. Hernia hiatal por deslizamiento con ascenso de la unión gastroesofágica. Esqueleto torácico sin lesiones traumáticas ni infiltrativas evidentes. Prótesis humeral derecha.
Impresión: Bronquiectasias derechas y signos de bronquiolitis constrictiva asociada. Signos enfermedad pulmonar intersticial fibrosa con patrón de neumonía intersticial usual (UIP). Aumento del diámetro de arteria pulmonar. Nódulo pulmonar derecho inespecífico.